Tomografía computada de tórax

Hallazgos:
Árbol traqueo bronquial principal permeable. Múltiples nódulos pulmonares bilaterales estables en número, aunque presentan mayor tamaño que en estudio previo, como ejemplo el de mayor tamaño, ubicado en el segmento basal anterior del lóbulo derecho, mide actualmente 24 mm y en el estudio anterior medía 21 mm. Se mantiene el leve derrame pleural derecho, con engrosamiento nodular de la pleura mas evidente que en estudio previo. Grandes vasos mediastínicos de calibre y trayecto normal. Placas de ateroma calcificadas en arco aórtico. Reservorio de quimioterapia en hemitórax derecho, con catéter venoso central yugular ipsilateral, con extremo distal en aurícula derecha. Corazón de tamaño normal. Adenopatías mediastínicas subcarinales e hiliares derechas de hasta 12 mm., sin cambios. Nódulo tiroideo en lóbulo izquierdo, sin cambios con respecto a estudio previo. Persisten las pequeñas imágenes escleróticas nodulares en el manubrio esternal y en el cuerpo vertebral de T10, sin cambios respecto a estudio previo. No han aparecido otras lesiones óseas.

Impresión:
Control de neoplasia de colon, progresión de los nódulos pulmonares y de compromiso secundario de la pleura a derecha. Adenopatías mediastínicas, sin cambios respecto al estudio previo. Nódulo tiroideo izquierdo, sin cambios.